Tomografía computada de tórax
Hallazgos: Árbol traqueo-bronquial principal permeable. Extenso compromiso pulmonar bilateral tanto periférico como peribroncovascular, caracterizado por vidrio esmerilado y condensación, el vidrio esmerilado predomina en regiones anteriores y superiores y las condensaciones hacia posterior y en las bases. No se identifican nódulos sospechosos. Superficies pleurales y pericardio sin alteraciones. Corazón de tamaño normal. Grandes vasos mediastínicos de trayecto y calibre normales. Ateromatosis aortocoronaria y de vasos supraaórticos. No se identifican linfonodos mediastínicos mayores 10 mm. Esqueleto torácico sin lesiones de aspecto agresivo.
Impresión diagnóstica: Compromiso parenquimatoso pulmonar bilateral multifocal altamente sugerente de neumopatía COVID 19. Ateromatosis aortocoronaria de vasos supraaórticos.